TC DE TÓRAX

DESCRIPCIÓN DE HALLAZGOS:
Árbol traqueo bronquial principal permeable. Pulmones adecuadamente insuflados, sin imágenes de condensación. Nódulo calcificado de 3 mm en el segmento posterior del lóbulo superior derecho, sin cambios. Superficies pleurales y pericardio sin alteraciones. Corazón de tamaño normal. Grandes vasos mediastínicos de trayecto y calibre normales. No se observan linfonodos mediastínicos aumentados de tamaño. Esqueleto torácico sin lesiones traumáticas ni infiltrativas evidentes.

IMPRESIÓN:
Nódulo pulmonar calcificado, sin cambios.